Tomografía computada de tórax

Descripción de hallazgos:
Examen técnicamente adecuado, con buena opacificación de la arteria pulmonar y sus ramas. No se observa defectos de llene el árbol arterial pulmonar compatibles con trombos. Tronco de la arteria pulmonar de 25 mm. Aumento de tamaño de la aurícula izquierda. Relación VD / VI menor a 1. Restantes vasos mediastínicos de trayecto y calibre conservados. No se observa linfonodos mediastínicos aumentados de tamaño. Superficies pleurales sin alteraciones. No se observa derrame pleural. Pericardio fino. Corazón de tamaño normal. Árbol tráqueo bronquial principal permeable. Pulmones adecuadamente insuflados. No se observa imágenes de condensación ni nódulos de aspecto sospechoso. Tenues opacidades reticulares periféricas de predominio en las zonas de declive que impresionan estar en corresponder a zonas hipo ventiladas. Esqueleto torácico sin lesiones traumáticas ni infiltrativas evidentes. Clips quirúrgico en el lecho vesicular.

Impresión:
Examen sin evidencias tromboembolismo pulmonar.